TC DE TÓRAX

HALLAZGOS:
Árbol traqueo-bronquial principal permeable. Opacidades en vidrio esmerilado difusas con marcado engrosamiento septal liso de aspecto congestivo. Leve derrame pleural bilateral, con atelectasias pasivas de los segmentos basales posteriores bilaterales. Pericardio sin alteraciones. Corazón aumentado de tamaño. Ateromatosis coronaria. Dilatación del tronco de la arteria pulmonar, mide 45 mm de diámetro. Grandes vasos mediastínicos de trayecto y calibre normales. Ateromatosis de la aorta, arco aórtico y vasos supraaórticos. Adenopatías paraaórticas, paratraqueales inferiores derechas y subcarinales de hasta 16 mm de diámetro menor. Espondilosis dorsal. Esqueleto torácico sin lesiones traumáticas ni de aspecto agresivo.

IMPRESIÓN:
. Signos de edema pulmonar. Leve derrame pleural bilateral. Cardiomegalia global. Ateromatosis aorto coronaria. Dilatación del tronco de la arteria pulmonar, sugerente de hipertensión pulmonar. Adenopatías mediastínicas de naturaleza indeterminada.